Hallazgos:
El nódulo pulmonar del segmento anterior del lóbulo inferior derecho mide 5.2cm, antes media 6.4. El nódulo inferior izquierdo mide 5 mm, no presenta cambios. Si bien persisten las imágenes de linfangitis carcinomatosa en el lóbulo superior izquierdo. El engrosamiento septal visible menos destacado que en el estudio anterior. No se observan focos de condensacion. Disminución de tamaño de linfonodos hiliares derechos. Ha disminuido la compresión de la arteria interlobar a este nivel. En el mediastino no se observan variaciones significativas. Adenopatías paracardiaca de menor tamaño que en estudio anterior, mide 1.1 cm. Corazón de tamaño normal.

Impresión diagnóstica:
Disminución de tamaño de nódulo pulmonar derecho y adenopatías hiliares de este mismo lado. Disminución del compromiso linfangítico visible en el lóbulo superior izquierdo. Disminución de tamaño de linfonodo paracardiaco.